Hallazgos:
Arbol traqueo-bronquial principal permeable. Pulmones hipoinsuflados. Se observan opacidades en vidrio esmerilado en región lingular izquierda, segmento posterior del LSD, segmentos basales de ambos lóbulos inferiores de mayor cuantía en LII. Superficies pleurales y pericardio sin alteraciones. Cardiomegalia. Grandes vasos mediastínicos de trayecto y calibre normales. Extensa ateromatosis cálcica de a nivel del arco aórtico y de arterias coronarias. No se observan linfonodos mediastínicos aumentados de tamaño. Cambios degenerativos costoesternales y esternoclaviculares bilaterales de mayor magnitud a derecha.

Impresión diagnóstica:
Opacidades pulmonares que pudiesen estar en contexto de proceso inflamatorio- infeccioso. Ateromatosis cálcica aórtica y de arterias coronarias.